Informe de TC de tórax

Hallazgos:
Árbol traqueo-bronquial principal permeable. No se observan imágenes de condensación. Nódulo pulmonar subcisural en segmento superior del LID de 3 mm sin cambios. Nódulo sólido en segmento basal antero-medial del LII adyacente a la pleura diafragmática, de leve mayor tamaño respecto a estudio previo, actualmente mide 7 mm (antes media 5 mm). Se ha hecho más evidente nódulo pulmonar de 2 mm en el segmento lateral del LM. (Img 100). No se evidencian otras lesiones nodulares sospechosas. Superficies pleurales y pericardio sin alteraciones. Corazón de tamaño normal. Grandes vasos mediastínicos de calibre y trayecto normales. Calcificaciones parietales aórticas. Adenopatias mediastínicas de mayor tamaño respecto a estudio previo, que tienen a formar conglomerados de hasta 7,5 cm (altura de la ventana aortopulmonar). Previamente a este mismo nivel medía 6,3 cm. Aumento de tamaño de adenopatía cervical inferior derecha que mide 3,5 cm y medía 2,9 cm. Esqueleto torácico sin lesiones óseas de aspecto agresivo.

Impresión:
Control de Ca renal derecho con adenopatías mediastínicas de mayor tamaño respecto a estudio previo. Pequeños nódulos pulmonares sólidos de discreto mayor tamaño respecto a estudio previo. Ateromatosis aórtica.